TC de tórax

Descripción de hallazgos:
Tráquea y bronquios principales permeables. Pulmones de volumen y arquitectura normal, sin imágenes de condensación o nódulos sospechosos. No hay derrame pleural ni pericárdico. Corazón y grandes vasos del mediastino de calibre y trayecto normales. No se demostró lesiones óseas.

Impresión:
Sin evidencias de diseminación torácica de primario conocido.